Informe de TC de tórax

Hallazgos:
Adecuada opacificación de la arteria pulmonar y sus ramas. No se observan defectos de llene en el árbol arterial pulmonar compatibles con trombos. Tronco de la arteria pulmonar de 22 mm de diámetro. Cámaras cardiacas de tamaño conservado, con relación VD/VI < 1. Pericardio sin alteraciones. Grandes vasos mediastínicos sin alteraciones. Adenopatías paratraqueales inferiores, subcarinales y subaórticas de hasta 11 mm. Focos de relleno alveolar hacia el aspecto decúbito de ambos lóbulos inferiores, que se asocia a engrosamiento septal de predominio bibasal y peribroncovascular, como signos de edema intersticial. Leve derrame pleural bilateral. Árbol traqueo-bronquial principal permeable. Esqueleto torácico sin lesiones traumáticas ni infiltrativas evidentes.

Impresión:
Examen sin evidencias de tromboembolismo pulmonar. Signos de edema pulmonar Adenopatías mediastínicas.